DESCRIPCIÓN DE HALLAZGOS:
Árbol tráqueo-bronquial principal permeable. Grandes vasos mediastínicos de trayecto y calibre normal. El tronco de la arteria pulmonar es de calibre normal, mide 25 mm. Pulmones bien insuflados, sin imágenes de condensación ni nódulos. No se observa derrame pleural. No se observa linfonodos mediastínicos aumentados de tamaño. Corazón de tamaño normal. No se observa derrame pericárdico. Nódulo del polo inferior del lóbulo tiroídeos izquierdo, de aproximadamente 23 mm, heterogéneo.

IMPRESIÓN:
Examen sin evidencias de diseminación intratoracica. Nódulo tiroídeo izquierdo, sin variaciones con respecto a examen previo.